INFORME DE TC DE TÓRAX

ANTECEDENTES:
Baja de peso en estudio.

HALLAZGOS:
Vía aérea permeable y calibre conservado. Parénquima sin focos de condensación o nódulos mayores 5 mm. Banda atelectásicas subsegmentarias basales bilaterales. Superficies pleurales normales. Aorta de trayecto y calibre conservado. Arteria pulmonar de calibre normal. Corazón de tamaño normal. Linfonodos hiliares y mediastínicos de tamaño normal. Estructura ósea sin lesiones. Pequeños nódulos tiroideos.

IMPRESIÓN:
Bandas atelectásicas basales.